INFORME DE TC DE TÓRAX
Antecedentes clínicos: Estenosis aórtica. Obs. Aneurisma de aorta. Tabaquismo. Válvula aorta bicúspide funcional, con severa calcificación de sus velos. Dilatación aneurismática de la aorta ascendente, con diámetro máximo estimado de 50 mm. Ateromatosis parcialmente calcificada de la arco de la aorta y porción descendente. En la porción descendente se observan algunas placas hipodensas complejas. La porción proximal al origen del tronco braquiocefálico izquierdo no muestra placas ateromatosis significativas. Placas de ateroma parcialmente calcificadas en origen de arteria subclavia izquierda, de calibre conservado. La arteria subclavia derecha es de calibre y trayecto conservados. También se observan placas parcialmente calcificadas en carótidas comunes y tronco braquiocefálico derecho. en el tronco braquiocefálico Las medidas de la aorta son las siguientes: Segmento Medida (mm) Anillo valvular aórtico 37 Porción sinusal 40 Unión sino-tubular 38 Aorta ascendente máximo 50 Aorta ascendente distal 39 Istmo 24 Aorta descendente 28 Aorta infradiafragmática 26 Tronco de la arteria pulmonar de 21 mm de diámetro. Corazón de tamaño conservado, con hipertrofia del VI, que alcanza un grosor máximo de hasta 24 mm a nivel del septo basal. Pequeño aneurisma apical ventricular izquierdo, de 11 mm sin trombos intracavitarios. Extensa calcificación de arterias coronarias. Dominancia izquierda. Linfonodos mediastínicos de tamaño normal. Superficies pleurales y pericardio sin alteraciones. Árbol traqueo-bronquial principal permeable. No se observa imagen de condensación. Opacidades apicales bilaterales, aspecto cicatricial. Opacidad nodular en vidrio esmerilado de 6 mm en el segmento basal lateral del lóbulo inferior derecho (imagen 204) y nódulo sólido de 5 mm en lóbulo medio (imagen 192).. Bullas apicales de hasta 20 mm a izquierda. Leve enfisema centroacinar y paraseptal. Esqueleto torácico sin lesiones de aspecto destructivo. Atrofia renal derecha de aspecto isquémico como hallazgo incidental.
IMPRESIÓN: Válvula aorta bicúspide, con severa enfermedad degenerativa. Dilatación aneurismática de la aorta ascendente. Signos de hipertrofia y pequeño aneurisma apical del VI. Ateromatosis aorta coronaria y de vasos supraaórticos. Leve enfisema pulmonar y bullas apicales.